Tomografía computada de tórax
Hallazgos: Vía aérea central permeable. Engrosamiento bronquial difuso. No se identifican focos de condensación ni nódulos pulmonares. Trazas de enfisema centroacinar. Enfisema paraseptal leve en lóbulo superior izquierdo. Superficies pleurales lisas, no se observa derrame pleural. Corazón de tamaño normal, sin derrame pericárdico. Tronco de la arteria pulmonar de 23 mm. Dilatación aneurismática de la rama izquierda de la arteria pulmonar hasta 29 mm. Resto de los grandes vasos mediastínicos de trayecto y calibre normales, permeables. No se observan adenopatías mediastínicas ni axilares. Esqueleto torácico sin lesiones óseas de aspecto agresivo. Tornillos en cabeza humeral derecha. Hernia diafragmática posterior derecha con contenido adiposo.
Impresión: Sin evidencias de diseminación al tórax. Dilatación aneurismática de la rama izquierda de la arteria pulmonar. Leve enfisema pulmonar.